TOMOGRAFÍA COMPUTADA DE TÓRAX
HALLAZGOS: Drenaje pleural derecho en posición subpulmonar. Neumotorax derecho de escasa cuantía. Foco de atenuación en vidrio esmerilado en el segmento anterior del lóbulo superior izquierdo. sin variaciones significativas, Ha aparecido un foco de condensación en el lobulo superior derecho, comprometiendo parcialmente el segmento apical y posterior y han aparecido densidades centrolobulillares en árbol en brote en la zona del segmento posterior no comprometida por la condensación. Ha aumentado el foco de condensación del lobulo inferior derecho Ha aumentado el derrame pleural a derecha y ha aparecido un derrame de moderada cuantía a izquierda. Condensación global del lobulo inferior izquierdo Cámaras cardíacas de tamaño normal. Arbol tráqueo bronquial principal permeable. El tronco de la arteria pulmonar se observa de calibre normal.